TC DE TÓRAX

DESCRIPCIÓN DE HALLAZGOS:
Artefacto de movimiento. Vía aérea principal permeable. Tubo endotraqueal con extremo a 40 mm de la carina. Pequeño foco de condensación que compromete parcialmente el lóbulo inferior derecho y foco de condensación periférica en el lóbulo inferior izquierdo, con componente atelectásico. Pequeños focos de relleno alveolar y opacidades en vidrio esmerilado y distribución en parche en el resto del parénquima pulmonar, especialmente en el lóbulo superior derecho. Nódulos pulmonares derechos de hasta 7 mm, mal delimitados. No se observa neumotórax. Leve derrame pleural derecho. Grandes vasos mediastínicos de trayecto y calibre conservado. Corazón de tamaño normal. Leve cantidad de líquido pericárdico. Linfonodos mediastínicos paratraqueales superiores de hasta 10 mm. Catéter venoso yugular derecho con extremo en vena cava superior y catéter yugular izquierdo con extremo en tronco venoso braquiocefálico derecho. Sonda enteral con extremo infradiafragmático. Aumento de densidad del tejido adiposo subcutáneo de la pared toraco-abdominal compatible con edema.

IMPRESIÓN:
Peuqeños focos de relleno alveolar sugerentes de neumonia . Leve derrame pleural derecho.